Hallazgos:
Árbol traqueo-bronquial principal permeable, con algunas secreciones en la tráquea. Engrosamiento bronquial difuso. Pulmones sin imágenes de condensación ni nódulos sospechosos. Bandas atelectásicas en segmento lateral del LM y língula. Moderado enfisema paraseptal y centrolobulillar de predominio en lóbulos superiores. Superficies pleurales y pericardio sin alteraciones. Corazón de tamaño normal. Calcificaciones en arterias coronarias. Grandes vasos mediastínicos de calibre y trayecto normales, ateromatosis cálcica de la aorta y de los vasos supraaórticos. No se observa linfonodos mediastínicos mayores de 10 mm. Espondilosis dorsal. Secuelas de fracturas costales bilaterales. Resto del esqueleto torácico sin lesiones traumáticas ni infiltrativas.

Impresión diagnóstica:
Moderado enfisema pulmonar. Ateromatosis cálcica de la aorta, coronaria y de vasos supraaórticos.